TC de tórax
Descripción de hallazgos: Árbol tráqueo-bronquial principal permeable. Lobectomía superior izquierda. Grandes vasos mediastínicos de trayecto y calibre normal. Pulmones bien insuflados, sin imágenes de condensación. Dos nódulos en vidrio esmerilado en el segmento apical del lóbulo superior derecho de 6 mm, tres nódulos de similares características en el segmento superior del lóbulo inferior derecho, el mayor de ellos de 5 mm. Un nódulo en vidrio esmerilado de 2 mm en el segmento basal anterior del lóbulo inferior derecho, dos en el segmento basal medial del lóbulo inferior derecho de 5 mm. y uno subpleural de 3 mm en el segmento lateral del lóbulo medio derecho No se observa derrame pleural. No se observa linfonodos mediastínicos aumentados de tamaño. Corazón de tamaño normal.
Impresión: Nódulos pulmonares en vidrio esmerilado puro, estables en tamaño y densidad con respecto a estudio previo.